Tomografía computada de tórax

Hallazgos:
Examen técnicamente adecuado, con buena opacificación de la arteria pulmonar y sus ramas. No se observa defectos de llene en el árbol arterial pulmonar compatibles con trombos. Tronco de la arteria pulmonar de 31 mm de diámetro. Cámaras cardiacas de tamaño aumentado, por dilatación de cámaras izquierdas. Adelgazamiento de la pared apical del VI, de aspecto secuelar isquémico. Leve derrame pericárdico. Stent en arteria coronaria DA. Restantes vasos mediastínicos sin alteraciones. Placas ateromatosas en el arco aórtico y troncos supraaórticos. No se identifica adenopatías hiliares ni mediastínicas. Árbol traqueobronquial principal permeable. Compromiso difuso tenue en vidrio esmerilado bilateral asociado a leve engrosamiento intersticial axial liso. No se identifica focos de condensación ni nódulos sospechosos. Atelectasia basales posteriores bilaterales Moderado derrame pleural bilateral, mayor derecha. Esqueleto torácico sin lesiones.

Impresión:
Examen sin evidencias de tromboembolismo pulmonar. Signos de leve edema pulmonar. Derrame pleural moderado bilateral y leve derrame pericárdico. Ateromatosis aortocoronaria. Dilatación de cámaras cardíacas izquierdas.